Hallazgos: Árbol traqueo-bronquial principal permeable. No se observan focos de condensación ni nódulos sospechosos. Pequeñas opacidades peribronquiales basales, de aspecto residual. Superficies pleurales y pericardio sin alteraciones. Corazón de tamaño normal. Grandes vasos mediastínicos de calibre normales. Aorta torácica elongada. No se observan linfonodos mediastínicos mayores de 10 mm . Esqueleto torácico sin lesiones traumáticas ni infiltrativas evidentes.
Impresión: Examen sin hallazgos sugerentes de diseminación de su enfermedad en el tórax.